Hallazgos: Tráquea y bronquios principales permeables. Cambios cicatriciales del lóbulo superior derecho, sin variaciones. Focos de condensación peribroncovascular en segmento superior del lóbulo inferior derecho, con impactaciones mucosas y nódulos satélite, sin cambios significativos. No se observa otros focos de condensación ni nódulos pulmonares. Moderado enfisema pulmonar centrolobulillar. Cisura accesoria del lóbulo inferior derecho. No se identifica derrame pleural ni pericárdico. Corazón de tamaño conservado. Grandes vasos mediastínicos permeables y de calibre conservado. Placas de ateroma aórticas y en vasos supraaórticos, de superficie irregular, que no determinan estenosis significativa. No se identifican linfonodos mediastínicos, hiliares ni axilares de tamaño aumentado. Reservorio de quimioterapia pectoral derecho, con extremo distal localizado en vena cava superior. Nódulos hipodensos el lóbulo tiroideo izquierdo, sin cambios. No se identifican lesiones óseas traumáticas ni infiltrativas. Lesión de densidad adiposa deltoidea izquierda, sin cambios. Hernias diafragmáicas posteriores con contenido adiposo.
Impresión: Examen sin hallazgos sugerentes de diseminación torácica de primario conocido ni cambios significativos.